Descripción de hallazgos:
Tráquea y bronquios principales permeables. Estabilidad de de los nódulos pulmonares periféricos subsólidos de 4 mm ubicados en los segmentos apical del LSD (imagen 76) y apicoposterior del LSI (imagen 70). El nódulo solido periférico de 6 mm en el segmento inferior de la língula (imagen 245), sin cambios. No han aparecido nuevos nódulos. Resolución de los focos de vidrio esmerilado en el LID, que eran sugerentes de compromiso inflamatorio infeccioso. Superficies pleurales y pericardio sin alteraciones. Corazón de tamaño normal. La aurícula izquierda en este estudio no dirigido muestra un área normal de 16 cm² aproximadamente. Grandes vasos mediastínicos permeables, de trayecto y calibre normales. Pequeñas adenopatías paracardiaca derecha de 6 mm y de la cadena mamaria interna menor de 5 mm, cambios. Linfonodos mediastínicos menores de 10 mm, en particular los paratraqueales y subcarinales actualmente son de tamaño normal. Esqueleto torácico sin lesión ósea traumática o infiltrativa. Reservorio de quimioterapia sobre el musculo pectoral mayor derecho, con extremo distal de catéter en vena cava superior.

Impresión:
Estabilidad en número y tamaño de los nódulos pulmonares que se controlan. Adenopatías paracardíaca y mamaria interna, estables. Resto del estudio sin nuevos hallazgos.